TC DE TÓRAX
DESCRIPCIÓN DE HALLAZGOS: Vía aérea principal permeable. Traqueostomía con tubo situado a 34 mm de la carina. No se observan focos de condensación ni nódulos pulmonares sospechosos. Fenómenos atelectásicos bibasales. No se observa neumotórax. Derrame pleural laminar izquierdo. Grandes vasos mediastínicos de calibre y trayecto normales. Catéter yugular interno derecho con extremo en vena cava superior. Corazón de tamaño conservado, con leve aumento de grosor de las paredes del ventrículo izquierdo. No se observa derrame pericárdico. Linfonodos mediastínicos de tamaño normal. Sonda enteral con extremo infradiafragmático.
IMPRESIÓN DIAGNÓSTICA: Derrame pleural laminar izquierdo. Leve hipertrofia ventricular izquierda.